Hallazgos:
Vía aérea principal permeable. Tubo traqueal a 53 mm de la carina. Derrame pleural bilateral moderado, de leve menor cuantía que en examen previo. Atelectasias parciales de los lóbulos inferiores, menores que en examen previo.. No se observa nódulos pulmonares sospechosos. Pequeño nódulo de 3 mm en el segmento anterior del lóbulo superior izquierdo (imagen 86), sin cambios. Imágenes aisladas enfisema centrolobulillar. Grandes vasos mediastínicos permeables y de calibre conservado. Corazón de tamaño. Calcificaciones en arterias coronarias. Se ha resuelto el derrame pericárdico. No se identifica adenopatías mediastínicas ni hiliares. Sonda enteral avanzada a abdomen. Catéteres centrales derechos con extremos distales en vena cava superior. Esqueleto torácico sin lesiones destructivas. Signos de edema del tejido adiposo subcutáneo de pared torácica.

Impresión:
Derrame pleural bilateral moderado de leve menor cuantía. Resolución del derrame pericárdico. Resto del examen sin variaciones significativas.